Hallazgos:
Arteria pulmonar permeable, adecuadamente contrastada, de calibre normal, el tronco mide 26 mm. No se observan defectos de llene sugerentes de trombo-embolismo pulmonar. Aorta de calibre normal con placas de ateroma, algunas de ellas calcificadas. Corazón aumentado de tamaño con electrodos de marca paso con electrodo en ventrículo derecho. Linfonodo de 18 mm en ventana aortopulmonar. Linfonodos hiliares bilaterales de hasta 15 mm. Condensación del lobar inferior izquierda con zonas de menor densidad en su espesor, asociado a extenso derrame pleural ipsilateral. Imágenes lineales parenquimatosas en lobulos medio e inferior derechos, algunos de disposición curvilinea, asociado a opacidades reticulares perifericas basales derechas. Engrosamiento pleural bilateral y placas pleurales calcificadas en el aspecto anterior del tercio superior del hemitórax derecho.

Impresión:
Examen sin signos de tromboembolismo pulmonar. Condensación lobar inferior izquierda, asociado a extenso derrame pleural, compatible con neumonia. Las alteraciones pulmonares y pleurales descritas son compatibles con exposición a asbesto. Adenopatías hiliares y mediastínica. Cardiomegalia. Ateromatosis cálcica aórtica.